Tomografía computada de tórax
Antecedentes clínicos: Esclerodermia. Obs enfermedad pulmonar difusa versus hipertensión pulmonar.
Descripción de hallazgos: Tráquea y bronquios permeables. No se observan focos de condensación ni nódulos mayores de 5 mm. Mínimo reticulado y aumento de atenuación en vidrio esmerilado subpleural bilateral de predominio basal. Superficies pleurales normales, sin derrame. Aorta torácica de trayecto y calibre conservado. Algunas placas de calcio en el cayado y aorta descendente. Tronco de la arteria pulmonar de calibre normal, mide 23 mm. Corazón de tamaño normal. No se observan adenopatías hiliares o mediastínicas. Esófago de calibre conservado. Estructura ósea sin lesiones destructivas o infiltrativas. Cambios degenerativos de columna dorsolumbar.
Impresión: Mínimo reticulado subpleural basal que puede estar en contexto de una enfermedad intersticial inicial. Aterosclerosis aórtica.